TOMOGRAFÍA COMPUTADA DE TÓRAX

HALLAZGOS:
Adecuada opacificación de la arteria pulmonar y sus principales ramas. No se identifican defectos de llenado que sugieran trombos. Tronco de la arteria pulmonar de calibre normal. Leve dilatación de la aorta ascendente hasta 20 mm, sin cambios. Prótesis valvular aórtica. Aneurisma de la aorta descendente, con prótesis endovascular, sin cambios. No hay signos de endoleaks. Aneurisma de la aorta infradiafragmática, sin cambios. Corazón de tamaño normal. Relación VD / VI menor de 1. Opacidades en vías del lado difusas bilaterales, asociada opacidades nodulares centrolobulillares de predominio bibasal, algunas con tendencia a confluir. Atelectasias basales izquierdas. Mínimo derrame pleural izquierdo. No se observa derrame pericárdico. Linfonodos mediastínicos de tamaño normal. Suturas esternales metálicas, continúas. No se observan lesiones infiltrativas en el estudio torácico.

IMPRESIÓN DIAGNÓSTICA:
Examen sin evidencias de tromboembolismo pulmonar. Compromiso inflamatorio infeccioso de tipo bronconeumónico bilateral. Aneurisma de aorta descendente, con endoprótesis, sin cambios. Aneurisma de la aorta infradiafragmática, sin cambios. Mínimo derrame pleural izquierdo.